TC DE TÓRAX

HALLAZGOS:
Examen técnicamente adecuado, con buena opacificación de la arteria pulmonar y sus ramas. Se identifica reflujo de medio de contraste hacia la vena acigos. No se observan defectos de llene en el árbol arterial pulmonar que sugieran trombos. Tronco de la arteria pulmonar de 21 mm de diámetro. Cámaras cardiacas de tamaño conservado, con relación VD/VI < 1. Pericardio sin alteraciones. Grandes vasos mediastínicos sin alteraciones. Ateromatosis aortica. Árbol traqueo-bronquial principal permeable. Derrame pleural derecho con atelectasia pasiva del lóbulo inferior ipsilateral. Atelectasia segmentaria del lóbulo medio. No se observan engrosamientos nodulares y/o irregulares de la superficie pleural. No se observan imágenes de condensación ni nódulos sospechosos. No se observan linfonodos mediastínicos aumentados de tamaño. Esqueleto torácico sin lesiones traumáticas ni infiltrativas evidentes. Higado disminuido de tamaño, de contorno nodular con hipertrofia relativa del lóbulo izquierdo y caudado. Ascitis moderada y con nódulos peritoneales de aspecto sólido. Dilatacion de la via biliar intrahepática y aerobilia, en el contexto de la derivación bilio-digestiva.

IMPRESIÓN:
Examen sin evidencias de tromboembolismo pulmonar. Derrame pleural derecho moderado a severo y atelectasia pasiva del lóbulo inferior ipsilateral. Atelectasia segmentaria del lóbulo medio. Signos de daño hepático crónico y ascitis. Nódulos peritoneales. Se sugiere estudio dirigido.